Informe de TC de tórax

Hallazgos:
No se observa el hematoma intramural de aorta descendente descrito en estudios previos. Ha desaparecido la formación sacular descrita en el origen de la arteria subclavia izquierda. Persisten placas de ateroma cálcicas a nivel de arco aórtico, aorta descendente y coronarias. No se observan imágenes sugerentes de disección, hematoma o úlcera aortica. Diámetros aórticos actuales en forma comparativa con los diámetros previos del año 2008 entre paréntesis son: Nivel valvular: 30 (30) mm Nivel sinusal: 54 (48) mm Nivel sinotubular:38 (36) mm Nivel tercio medio aorta ascendente: 43 (42) mm Nivel arco aortivo previo a tornco arterioso: 39 (36) mm Nivel arco aortico entre emergencia de arteria carotida y subclavia izquierda: 32 (30) mm Nivel de Istmo: 31 (30) mm Nivel aorta descendente proximal (diámetro máximo): 42 (39) mm Nivel aorta descendente en relacion a bronquio fuente izquierdo: 27 (31) Nivel aorta descendente en relación a venas pulmonares inferiores: 28 (28) Persiste de similar tamaño y características la formación sacular adyacente a la emergencia del tronco celíaco. No se observa compromiso del lumen del tronco celiaco ni sus ramas. Tronco de arteria pulmonar de calibre normal, mide 25 mm. No se observan imágenes sugerentes de tromboembolismo. Relación VD/VI < 1. Via aérea central permeable. No se observan imágenes sugerentes de condensación ni nódulos. No se observa derrame pleural ni neumotórax. Linfonodos mediastínicos de aspecto reactivo menores de 10 mm. No se observa derrame pericárdico.

Impresión:
Control de hematoma intramural aortico que ha evolucionado con regresión del hematoma y con dilatación aneurismática de aorta torácica a nivel sinusal y de aorta descendente proximal, significativamente mayor que en examen previo 2008. Ateromatosis cálcica aortocoronaria.